TC de tórax
Hallazgos: Árbol traqueo-bronquial principal permeable. Extenso foco de condensación del lóbulo medio, con presencia de algunos nódulos centrolobulillares hacia la periferia pulmonar. Superficies pleurales y pericardio sin alteraciones. Corazón de tamaño normal. Grandes vasos mediastínicos de trayecto y calibre normales. Ateromatosis aorto-coronaria. No se observan linfonodos mediastínicos mayores de 10 mm en su eje menor. Esqueleto torácico sin lesiones traumáticas ni infiltrativas evidentes. Espondilosis dorsal multisegmentaria. Aumento del diámetro anteroposterior de ambos lóbulos tiroideos. Incidentalmente se identifica disminución de la densidad tomográfica del parénquima hepático. Engrosamiento nodular de la glándula suprarrenal derecha.
Impresión: Foco de condensación en lóbulo medio. Ateromatosis aorto-coronaria. Bocio difuso. Se sugiere estudio con ecografía tiroidea. Esteatosis hepática. Engrosamiento nodular de la glándula suprarrenal derecha.